Hallazgos: Árbol traqueo-bronquial principal permeable. Pulmones sin imágenes de condensación ni nódulos sospechosos. No se observa derrame pleural ni neumotórax. Corazón de tamaño normal. No se identifica derrame pericárdico. Grandes vasos mediastínicos de trayecto y calibre normales. No se observan linfonodos mediastínicos aumentados de tamaño. En el arco anterior de la 6 costilla derecha se identifica un resalte en la cortical ósea, con un área de mayor esclerosis, no visible en estudio previo, que impresiona corresponder a una fractura costal.
Impresión: Examen sin evidencias de diseminación torácica de primario conocido. Fractura no desplazada en el sexto arco costal derecho.